Informe de TC de tórax

Antecedentes:
Obs. Nódulo pulmonar basal derecha.

Hallazgos:
Tráquea y bronquios permeables. Engrosamiento bronquial bilateral. Atelectasia y cambios cicatriciales en el lóbulo superior derecho que comprometen principalmente el segmento anterior con algunas bronquiectasias asociadas. Enfisema pulmonar de los lóbulos superiores, mayor derecha. Pequeños granulomas calcificados. No se observan focos de condensación ni nódulos sospechosos. Ascenso del hemidiafragma izquierdo moderado que puede corresponder a una parálisis frénica. Atelectasia pasiva en el lóbulo inferior y la língula. No se observa derrame pleural. Aorta torácica y arteria pulmonar de calibre conservado. Leve engrosamiento en relación a la pared lateral del arco aórtico, parcialmente evaluable en este estudio sin uso de contraste y que puede tener relación con el recorrido del nervio frénico. Corazón de tamaño normal. No se observan adenopatías hiliares o mediastínicas. Ganglios mediastínicos e hiliares calcificados. Linfonodos cervicales inferiores y axilares normales. Fracturas costales izquierdas consolidadas.

Impresión:
Cambios cicatriciales en el lóbulo superior derecho. Escasas bronquiectasias. Enfisema pulmonar. Ascenso del hemidiafragma izquierdo que puede ser secundario parálisis frénica. Atelectasia pasiva basal izquierda. Engrosamiento inespecífico de la pared del cayado aórtico. Se sugiere considerar evaluar con medio de contraste.